Informe de TC de tórax
Hallazgos: Vía aérea principal permeable. No se observan imágenes de condensación. Pequeño foco de enfisema paraseptal en el aspecto anterior del lóbulo superior izquierdo, de leve mayor tamaño que en examen previo. No se observa derrame pleural ni neumotórax. Pequeñas placas pleurales calcificadas derechas. Grandes vasos mediastínicos de trayecto y calibre conservados. Corazón de tamaño normal. En el ventrículo derecho se identifica una imagen endoluminal hipodensa, no visible en examen previo, que podría corresponder a trombo. Linfonodos mediastínicos de tamaño normal. Pequeña hernia hiatal por deslizamiento. Reservorio de quimioterapia en pared torácica anterior izquierda, con catéter con extremo en vena cava superior.
Impresión: Leve enfisema pulmonar. Probable trombo intraventricular derecho. Pequeña hernia hiatal por deslizamiento.